Informe de TC de tórax
Hallazgos: Adquisición realizada sin medio de contraste. Árbol traqueo-bronquial principal permeable. Nódulo de 12 mm calcificado en el lumen distal del bronquio para el segmento basal anterior del LID (imagen 106), el que se encuentra algo dilatado, sugerente de broncocele. Nódulo calcificado benigno de 2 mm (imagen 53) en el LM. No se observa otros nódulos. Mínimo enfisema centrolobulillar Superficies pleurales y pericardio sin alteraciones. Corazón de tamaño normal. El tronco de la arteria pulmonar es de tamaño normal, mide 26 mm. Algunas placas calcificadas coronarias. Grandes vasos mediastínicos de trayecto normal. La aorta ascendente mide 41 mm. Ateromatosis aortica calcificada. No se observa linfonodos mediastínicos mayores de 10 mm de diámetro menor. Linfonodo hiliar derecho calcificado. Esqueleto torácico sin lesiones traumáticas ni infiltrativas evidentes.
Impresión diagnóstica: Mínimo enfisema pulmonar. Leve dilatación de aorta ascendente. Ateromatosis aortica y coronaria.